Descripción de hallazgos:
Tráquea y bronquios principales permeables. Pulmones insuflados, sin imágenes de condensación ni nódulos. No observo derrame pleural, ni pericárdico. Corazón y vasos mediastino de calibre y trayecto normal, como variante hay origen independiente de la vertebral izquierda directo desde el arco. No se demostró adenopatías mediastínicas. Nódulo en lóbulo tiroideo derecho que sugiere caracterizar con ultrasonido.

Impresión:
Nódulo tiroideo.